Tomografía computada de tórax

Descripción de hallazgos:
Vía aérea central permeable. Escasas opacidades en vidrio esmerilado en el segmento lingular inferior. No se observan focos de condensación ni nódulos sospechosos. dos pequeños nódulos calcificados menores de 2 mm, benignos. Superficies pleurales sin alteraciones. Corazón de tamaño normal. No se observa derrame pericárdico. Grandes vasos mediastínicos de trayecto calibre normales. No se observan adenopatías mediastínicas, hiliares ni axilares. Tampoco hay evidencia de lesiones óseas traumáticas ni infiltrativas evidentes. Espondilosis dorsal con formación de puentes óseos en columna dorsal inferior.

Impresión diagnóstica:
Escasas opacidades en vidrio esmerilado en la língula inespecíficas, con mayor probabilidad origen inflamatorio.